Tomografía computada de tórax

Hallazgos:
Árbol traqueo-bronquial principal permeable. Marcado disminución de volumen del lóbulo superior derecho y lóbulo medio, asociado a bronquiectasias en dichos segmentos, con múltiples trayectos vasculares arrosariados en relación a ellos, dependientes de arterias bronquiales y vena pulmonar derecha. El tronco anterior de la arteria pulmonar derecha es atrófico, y no da ramas intraparenquimatosas. Zona discreta de retículo asociado a vidrio esmerilado en segmento superior del lóbulo inferior derecho, asociado a bronquielectasias por tracción. Leve atenuación en mosaico bilateral. Se observa aumento del tejido adiposo extrapleural. Pleura y pericardio sin alteraciones. Aorta y vasos supraaóticos de calibre y trayecto conservados. Algunas placas calcificadas en el arco aórtico. Tronco anterior de la arteria pulmonar derecha, con falta de representación distal. Ramas de la vena pulmonar derecha y arterias bronquiales dilatadas y tortuosas, las arterias bronquiales emergen de la aorta descendente, mide hasta 3,6 mm y del arco aórtico, midiendo hasta 3,8 mm. Corazón de tamaño normal lateralizado hacia la derecha secundario a atelectasia parcial de lóbulo superior derecho y lóbulo medio. La cámara auricular izquierda presenta una banda que separa la cámara en dos al menos parcialmente. Linfonodo paratraqueal superior derecho de 9 mm de diámetro mayor. Cambios degenerativos de la columna dorsal. No se observan lesiones óseas traumáticas ni destructivas. Se identifican infiltración adiposa del músculo infraespinoso a derecha. Numerosos divertículos de colon, sin signos de complicación. Pequeñas hernias de Bochdalek bilateral, con contenido adiposo.

Impresión:
Atrofia del LSD y LM, de aspecto secuelar antiguo. Dilatación de arterias bronquiales.